Descripción de hallazgos: Vía aérea principal permeable. Escasas secreciones traqueales. No se observa imágenes de condensación ni nódulos pulmonares sospechosos. Superficies pleurales y pericardio sin alteraciones. Corazón de tamaño normal. Calcificaciones en vasos coronarios. Grandes vasos mediastínicos permeables, de calibre normal. Escasas placas ateromatosas en arco aórtico. No se observan linfonodos mediastínicos mayores de 10 mm. No se identifican lesiones óseas traumáticas ni destructivas. Cambios degenerativos de la columna dorsal, con un gran osteofito en el aspecto lateral derecho de la columna, que puede corresponder a la imagen proyectada en los cuerpos vertebrales dorsales bajos descrita en radiografía. Hígado con imagen de aspecto quístico de 7 mm en el segmento VIII. Imágenes quísticas en el seno renal izquierdo, con el aspecto de quistes parapiélicos. Pequeño esplénulo de 9 mm. Nódulo tiroideo derecho de 5 mm, parcialmente calcificado. Divertículos colónicos sin signos de complicación.
Impresión: Estudio sin evidencia de lesión pulmonar sospechosa. Ateromatosis aortocoronaria. Nódulo tiroideo derecho. Cambios degenerativos de la columna dorsal.